Descripción de hallazgos: Examen técnicamente adecuado, con buena opacificación de la arteria pulmonar y sus ramas. No se observan defectos de llene endovasculares en el árbol arterial pulmonar compatibles con trombos. Tronco de la arteria pulmonar de 23 mm de diámetro. Relación VD/VI < 1. Ambos valores en rango normal. Grandes vasos mediastínicos sin alteraciones. No se observan linfonodos mediastínicos aumentados de tamaño. Corazón de tamaño normal. No se observa derrame pleural ni neumotórax. Leve derrame pericardico. Ha desaparecido el extenso neumomediastino visible en examen previo. Árbol traqueo-bronquial principal permeable. Tubo endotraqueal con su extremo distal a 4 cm de la carina. Remisión parcial de las opacidades pulmonares bilaterales en vidrio esmerilado, de predominio periférico, con áreas de condensación en los lóbulos inferiores. Esqueleto torácico sin lesiones. Sonda enteral avanzada hasta el antro gástrico
Impresión: Examen sin evidencias de tromboembolismo pulmonar.